Informe de TC de tórax

Hallazgos:
Examen técnicamente adecuado, con buena opacificación de la arteria pulmonar y sus ramas. No se identifican defectos de llene sugerentes de la presencia de trombos. Tronco de la arteria pulmonar de 29 mm Cavidades cardíacas de tamaño conservado, con relación VD /VI menor a 1. No se observa derrame pleural ni pericárdico. Tenue engrosamiento intersticial subpleural bilateral, más abundante en regiones posteriores, que pudieran reflejar congestión pulmonar. No se identifican áreas de condensación ni nódulos pulmonares sospechosos. Opacidades subpleurales bibasales, de aspecto atelectásico. Aorta de calibre y trayecto normal, con placas ateroma calcificada las paredes. Calcificaciones en origen de los troncos supraaórticos. No se observan adenopatías mediastínicas ni axilares. Esqueleto torácico sin lesiones destructivas ni infiltrativas evidentes.

Impresión:
Examen sin evidencias de tromboembolismo pulmonar. Leve engrosamiento intersticial pulmonar bilateral de aspecto congestivo. Ateromatosis aórtica y de vasos supraaórticos.